Descripción de hallazgos: Tráquea y bronquios principales permeables, de calibre normal. No se observan focos de condensación. Escaso vidrio esmerilado periférico en el LM, sin bronquiectasias por tracción ni panal, inespecífico. Nódulo sólido subpleural de 4 mm en el segmento basal posterior del lóbulo inferior derecho (Imagen 280). No se observa nódulos de carácter sospechoso. Mínimo de enfisema centrolobulillar. No se identifica derrame pleural ni pericárdico. Corazón de tamaño normal. Grandes vasos mediastínicos de calibre conservado, ateromatosis aórtica. No se identifican linfonodos mediastínicos, hiliares ni axilares aumentados de tamaño. Dos nódulos mamarios derechos de 9 mm. Lesiones pequeñas hipodensas en cuerpos vertebrales, inespecíficas. Disminución difusa de la densidad hepática, compatible con esteatosis. Pequeño nódulo exofítico renal izquierdo de 7 mm hiperdenso. Pequeñas hernias diafragmáticas posteriores bilaterales, con contenido adiposo.
Impresión: Ateromatosis aórtica. Nódulos mamarios derechos y pequeño nódulo renal izquierdo.